TC de tórax
Descripción de hallazgos: Tráquea y bronquios principales permeables. No se observan focos de condensación. Persisten los dos nódulos sólidos de 5 y 3 mm en los segmentos superior y basal lateral del lóbulo inferior derecho, sin cambios. No han aparecido otros nódulos. Superficies pleurales sin alteraciones. Corazón de tamaño normal, no se observa derrame pericárdico. Grandes vasos mediastínicos permeables y de calibre normal. No se identifican linfonodos aumentados de tamaño. Aumento difuso del tamaño de la glándula tiroides, sin cambios. No se identificaron lesiones óseas de carácter agresivo. Reservorio de quimioterapia en la región pectoral superior derecha con extremo distal del catéter en la vena cava superior.
Impresión: Pequeños nódulos pulmonares derechos estables. Bocio difuso.